INFORME DE TC DE TÓRAX

DESCRIPCIÓN DE HALLAZGOS:
Examen técnicamente adecuado, con buena opacificación de la arteria pulmonar y sus ramas. No se observan defectos de llene en el árbol arterial pulmonar compatibles con trombos. Tronco de la arteria pulmonar de 40 mm de diámetro. Corazón globalmente aumentado de tamaño, con relación VD/VI > 1. Grandes vasos mediastínicos de trayecto conservado, ateromatosis calcificada de la aorta ascendente, arco aórtico, aorta descendente y arterias coronarias. No se identifica puntos de extravasación del medio de contraste. Linfonodos mediastínicos prominentes, los cuales miden hasta 9 mm el eje menor. Superficies pleurales engrosadas, con leve cantidad de derrame pleural. Leve derrame pericárdico. Árbol traqueo-bronquial principal permeable. Aumento de las zonas de panalización principalmente ubicadas en zonas subpleurales y de mayor cuantía en segmentos basales posteriores, las que se encuentran asociadas a bronquiectasias, bronquiolectasias por tracción e imágenes reticulares. En este examen también se observa aumento las zonas con opacidad en vidrio esmerilado de forma parcheada sin gradiente cefalocaudal. Pequeñas bandas atelectásicas subsegmentarias. Nódulos pulmonares calcificados sin cambios respecto a estudio previo. Esqueleto torácico sin lesiones traumáticas no destructivas evidentes.

IMPRESIÓN:
Examen sin evidencias de tromboembolismo pulmonar ni de sitios de sangrado activo. Progresión de la fibrosis pulmonar tipo UIP, asimismo se observa aumento de las zonas en vidrio esmerilado, esta última por estar en contexto de patología inflamatoria - Infecciosa o hemorragia alveolar dentro de otros diagnósticos diferenciales. Controlar. Crecimiento global de las cavidades cardíacas, asociado a signos de hipertensión pulmonar. Leve derrame pleural y pericárdico. Ateromatosis calcificada de arterias coronarias y de la aorta.